TC de tórax
Hallazgos: Árbol traqueo-bronquial principal permeable. Se identifican múltiples focos de condensación, asociado a engrosamiento septal y vidrio esmerilado, de distribución peribroncovascular que compromete casi la totalidad del lóbulo superior izquierdo y el segmento superior del lóbulo inferior del mismo lado. Pequeño nódulo subpleural en el lóbulo superior derecho (imagen 86), mide 2 mm, de aspecto inespecífico. Leve a moderado enfisema paraseptal de predominio en lóbulos inferiores. Algunas atelectasias subsegmentarias basales izquierdas. Superficies pleurales y pericardio sin alteraciones. Corazón de tamaño normal. Imagen con características de válvula tricúspide protésica y electrodos epicárdicos. Grandes vasos mediastínicos de trayecto normal. La arteria pulmonar con diámetro de 32mm en su tronco principal, su rama derecha con diámetro de 29mm y la izquierda de 38mm, aproximadamente. No se observan linfonodos mediastínicos aumentados de tamaño en este estudio no contrastado. Esqueleto torácico sin lesiones traumáticas ni infiltrativas evidentes. Cambios degenerativos discales multisegmentarios.Sutura esternal con alambres.
Impresión: Los hallazgos descritos en parénquima pulmonar izquierdo sugieren corresponder a etiología inflamatoria-infecciosa, en los diagnósticos diferenciales considerar hemorragia alveolar. Aumento del diámetro de arterias pulmonares, considerar hipertensión pulmonar.